DESCRIPCIÓN DE HALLAZGOS: Examen limitado parcialmente por artefacto de movimiento. Árbol traqueo-bronquial principal permeable. Se observa algunas opacidades con atenuación en vidrio esmerilado de distribución parcheada en ambos lóbulos superiores, mayor a izquierda. Bandas atelectásicas bibasales. En la periferia del segmento anterior del lóbulo inferior derecho, se observa un nódulo sólido de 6 mm (Imagen 189, serie). En el lóbulo superior izquierdo la regiones basales se observan engrosamiento liso de septos interlobulillares que sugiere edema intersticial. No se observa imágenes de condensación ni derrame pleural. Corazón de tamaño normal. Pericardio sin alteraciones. Tronco de la arteria pulmonar levemente aumentada de calibre, mide 31 mm. Resto de los vasos mediastínicos de calibre y trayecto conservados. Ateromatosis aórtica y de vasos coronarios. No se observa linfonodos mediastínicos aumentados de tamaño. Esqueleto torácico sin lesiones traumáticas ni infiltrativas.
IMPRESIÓN: Signos de edema intersticial. Opacidades en vidrio esmerilado inespecíficas que pueden ser de origen inflamatorio. Nódulo pulmonar del LID, de carácter inespecífico. Leve aumento de calibre del tronco de la arteria pulmonar. Ateromatosis aórtica y de vasos coronarios.